TC de tórax
Descripción de hallazgos: Examen técnicamente adecuado, con buena opacificación de la arteria pulmonar y sus ramas. No se observan defectos de llene en el árbol arterial pulmonar compatible con trombos. Pérdida de definición de ramas subsegmentarias para el lóbulo medio, sin dilatación de éstas ni imagen categórica de trombo. Tronco de la arteria pulmonar de 24 mm de diámetro. Cámaras cardiacas de tamaño conservado, con relación VD/VI < 1. Aorta de calibre normal, con escasas calcificaciones parietales. Traquea y bronquios principales permeables, ocupación parcial de la tráquea y del bronquio interlobar derecho por secreciones. Focos de condensación en ambos lóbulos inferiores, comprometiendo predominantemente los segmentos posteriores, asociado a broncograma aéreo, engrosamiento peribronquial, a pequeños nódulos de distribución centrolobulillar y a imágenes en árbol en brote. Área en vidrio esmerilado en el segmento anterior del lóbulo superior derecho. Mínimo derrame pleural izquierdo. No se observa derrame pericárdico. No se observan linfonodos mediastínicos ni hiliares aumentados de tamaño. Mínimo enfisema paraseptal, sin cambios. Esófago con sonda enteral con extremo subdiafragmático. Escaso enfisema en las partes blandas cervicales derechas. Esqueleto torácico sin lesiones.
Impresión: Examen sin evidencias de tromboembolismo pulmonar. Focos de condensación en ambos lóbulos inferiores asociado signos bronquiolitis. Área inespecífica en vidrio esmerilado en el LSD, probablemente del mismo origen inflamatorio-infeccioso. Mínimo derrame pleural izquierdo. Escaso enfisema en las partes blandas cervicales derechas. Ateromatosis aórtica.